Tomografía computada de tórax
Descripción de hallazgos: Árbol traqueo-bronquial principal permeable. Tenues opacidades en vidrio esmerilados, en todos los lóbulos pulmonares, predominantemente periféricas y algunas nodulares, asociado algunos focos de condensación basales derechos y bandas parenquimatosas subpleurales bibasales. No se observa derrame pleural. Corazón de tamaño normal. Superficie pericárdica sin alteraciones Grandes vasos mediastínicos de calibre normales. No se observan linfonodos mediastínicos ni axiales mayores de 10 mm. En el esqueleto torácico no se observan lesiones óseas destructivas. Al menos 5 lesiones focales hepáticas hipodensas, de aspecto quísticas, de densidad menor a 10 UH y la de mayor de tamaño de 15 mm.
Impresión: Neumopatía multifocal, con hallazgos altamente sospechosos de neumonía por COVID 19. Lesiones hepáticas de aspecto quísticas.